Tomografía computada de tórax

Descripción de hallazgos:
El pequeño nódulo ubicado en el lóbulo medio no presenta cambios, morfología ni tamaño. No se observan otros nódulos. Placa pleural derecha calcificada. Grandes vasos de configuración y calibre normal. Corazón de tamaño conservado. No se observa linfonodos hiliares o mediastínicos aumentados de tamaño. Colelitiasis múltiple como hallazgo incidental.

Impresión:
Pequeño nódulo pulmonar derecho sin cambios al comparar con estudio previo. Placa pleural derecha calcificada.